Tomografía computada de tórax

Hallazgos:
Tráquea y bronquios principales permeables, de calibre conservado. Corazón de tamaño normal. No se identifica derrame pericárdico. Aorta y ramas supra aórticas principales, permeables, de calibre normal. No se identifican adenopatías mediastínicas. En el parénquima pulmonar no se identifica signos de condensación ni nódulos. No se observa derrame pleural ni neumotórax.

Impresión diagnóstica:
Examen sin hallazgos de significado patológico.